Informe de TC de tórax
Hallazgos: Examen limitado por artefacto de movimiento respiratorio y del paciente. Tráquea y bronquios principales permeables, con escasas secreciones. Pulmones sin focos de condensación. Presencia de extensas bronquiectasias y bronquiolectasias por tracción, asociadas a opacidades reticulares y vidrio esmerilado, mayores en el pulmón derecho, asimétricas, de predomino peribroncovascular, con leve gradiente ápico-basal y algunos focos de panalización. Llama la atención que existen lobulillos secundarios y algunos micronódulos centrolobulillares mal definidos en el lóbulo superior izquierdo. No se observa nódulos sospechosos. Pleuras y pericardio sin alteraciones. Leve cardiomegalia. Grandes vasos mediastínicos de trayecto normal. Dilatación del tronco de la arteria pulmonar, mide 32 mm de calibre. Ateromatosis aortocoronaria y de ramas supraaórticas. Adenopatías hiliares bilaterales de hasta 12 mm y una adenopatía subaórtica de hasta 14 mm de diámetro menor. Restantes linfonodos menores de 10 mm de diámetro menor. Esqueleto torácico sin lesiones óseas traumáticas. Pequeña hernia hiatal por deslizamiento.
Impresión diagnóstica: Hallazgos compatibles con enfermedad pulmonar intersticial difusa con fibrosis. Considerar dentro del diagnóstico diferencial neumonía por hipersensibilidad. Dilatación del tronco de la arteria pulmonar que puede estar en contexto de hipertensión pulmonar. Adenopatías hiliares bilaterales y mediastínicas. Ateromatosis aortocoronaria y de ramas supraaórticas. Leve cardiomegalia. Pequeña hernia hiatal por deslizamiento.